Informe de TC de tórax
Hallazgos: Tráquea y bronquios principales permeables. Las áreas de condensación derechas conocidas han aumentado de tamaño a nivel del ápice, las del lóbulo medio e inferior exhiben similares características en estudio previo. Leve aumento de tamaño de las cavitaciones presentes en el espesor de las áreas de condensación. Aumento de tamaño de los nódulos pulmonares bilaterales que se controlan, del segmento basal lateral del lóbulo inferior derecho actualmente mide 15 mm versus 12 mm (imagen 153), el del segmento basal posterior del lóbulo inferior izquierdo mide 16 mm versus 12 mm (imagen 153) y nódulo cavitado del segmento basal posterior del lóbulo inferior izquierdo de 9,5 mm versus 8 mm (imagen 145). Enfisema y cambios fibróticos subpleurales de similar magnitud. Corazón de tamaño normal. No ha aparecido derrame pericárdico. En este control no hay representación de la vena yugular interna izquierda, posiblemente secuela de trombosis. Restantes vasos mediastínicos de calibre normal. Calcificaciones parietales en aorta, vasos supraaórticos y coronarias. Persisten adenopatías mediastínicas sin variaciones significativas, a modo ejemplo la de mayor tamaño en situación paratraqueal derecha mide 26 mm. No se observa lesiones óseas de aspecto agresivo.
Impresión: Aumento de tamaño de los nódulos pulmonares bilaterales, conocidos. Leve aumento de extensión de las condensaciones pulmonares derechas. Signos de trombosis venosa crónica yugular interna izquierda. Resto sin cambios significativos.